Hallazgos: Vía aérea principal permeable. No se observa focos de condensación ni nódulos pulmonares. No se observa derrame pleural. Grandes vasos mediastínicos permeables y de calibre normal. Corazón de tamaño normal. No se observa derrame pericárdico. No se observa adenopatías. Esqueleto sin lesiones destructivas.
Impresión: Sin evidencias de diseminación secundaria.